Hallazgos:
Tráquea y bronquios fuentes permeables. Engrosamiento difuso de las paredes bronquiales e imágenes de impactación mucosa mayor hacia ambos lóbulos inferiores, siendo más acentuado a izquierda, donde se observan bronquiectasias cilíndricas y quísticas con atelectasia de aspecto cicatricial. También se observan bronquiectasias cilíndricas en base derecha y leve dilatación bronquial en la língula. Menor densidad parenquimatosa y de la vascularización periférica del lóbulo inferior izquierdo. En menor magnitud se aprecian similares alteraciones en lóbulo inferior derecho y língula. Persisten las opacidades peribronquiales y nodulares centrolobulillares nodulares en los segmentos basales de ambos lóbulos inferiores y língula. Nódulo sólido en el segmento apical de 5 mm, sin cambios (72). No se observan focos de condensación. Corazón de tamaño normal. Calcificaciones coronarias. Superficies pleurales y pericardio sin alteraciones. Grandes vasos mediastínicos de calibre trayecto conservados. Placas ateromatosas calcificadas aórticas. No se observan linfonodos mediastínicos mayores de 10 mm. Esqueleto torácico sin lesiones destructivas. Cambios degenerativos en columna dorsal.

Impresión:
Atelectasia de aspecto crónico - cicatricial en el lóbulo inferior izquierdo, que no ha varíado significativamente. Bronquiectasias bibasales, mayores a izquierda. Opacidades nodulares peribronquiales y centrolobulillares bibasales de aspecto inflamatorio infeccioso, posiblemente crónico. Ateromatosis aortocoronaria y de vasos supraaórticos.